Informe de TC de tórax

Hallazgos:
Engrosamiento difuso de la traquea Grandes vasos mediastínicos de trayecto y calibre normal. Retornos venosos pulmonares y sistémicos de aspecto normal. Pulmones bien insuflados. Ascenso hemidiafragma izquierdo. En ambos lóbulos superiores pulmonares se observan imágenes en banda, cicatriciales, con escasas calcificaciones. También se observan bulas. La bula del ápice derecho mide 42 x 25 mm. Otra bula en el LID mide 70mm por 20 mm. Signos de enfisema paraseptal en lóbulos superiores y LID. En el segmento medial del LID se aprecian opacidades con imágenes de árbol en brote. No se observan nódulos pulmonares mayores de 3 mm. No se observa derrame pleural. No se observa linfonodos mediastínicos aumentados de tamaño. Corazón de tamaño normal. No se observan masas ni adenopatías axilares.

Impresión:
Cicatrices en ambos ápices pulmonares. Enfisema paraseptal. Bulas en lóbulos superiores e inferior derecho. Imágenes de árbol en brote en el LID segmento medial sugerentes de bronquiolitis infecciosa.